Descripción de hallazgos:
Tráquea y bronquios principales permeables, de calibre conservado. Campos pulmonares sin imágenes de condensación. No se identifican nódulos pulmonares sospechosos. Superficies pleurales sin alteraciones. Corazón aumentado de tamaño en el VI. No se observa derrame pericárdico. Grandes vasos mediastínicos de calibre y trayecto conservados. No se observan linfonodos mediastínicos aumentados de tamaño. Tiroides de estructura heterogénea. Esqueleto óseo torácico sin lesiones destructivas.

Impresión:
Leve aumento de tamaño del ventrículo izquierdo.